Hallazgos:
Vía aérea principal permeable, con algunas secreciones en el lumen de la tráquea, bronquio fuente y bronquios lobares izquierdos y fenómenos de impactación mucosa en la vía aérea distal izquierda. Engrosamiento de las paredes bronquiales a izquierda. Algunas bronquiectasias cilíndricas en la língula. Opacidades nodulares centrolobulillares, la mayoría con distribución en árbol en brote en língula y lóbulo inferior izquierdo. Escasas áreas de relleno alveolar periféricas en língula y LII. Mínimo engrosamiento septal basal en el LII. Superficies pleurales lisas, sin derrame. Corazón de tamaño normal. Leve derrame pericárdico. Aumento de calibre del tronco de la arteria pulmonar, mide 34 mm. Placas de ateroma calcificadas en aorta torácica y ramas principales. En el tercio medio del arco aórtico destaca una dilatación focal de su pared lateral izquierda, que mide 6 x 14 mm. Placas de ateroma calcificadas en arterias coronarias. No se identifica linfonodos mediastínicos aumentados de tamaño. Linfonodo hiliar izquierdo de 8 mm. Signos de daño hepático crónico e hipertensión portal. Lesión quística parcialmente calcificada en glándula suprarrenal derecha.

Impresión:
Hallazgos compatibles con bronquiolitis infecciosa izquierda. Algunas bronquiectasias en la língula. Pequeño aneurisma sacular del arco aórtico y arteriosclerosis de aorta, ramas supraaórticas y arterias coronarias. Dilatación del tronco de la arteria pulmonar. Leve derrame pericárdico.